Descripción de hallazgos:
Vía aérea central permeable. No identifico focos de condensación ni nódulos sospechosos. Micronódulos con distribución perilinfática en los lóbulos superiores. Nódulo calcificado pericisural izquierdo, sin significado patológico. Mínimo enfisema pulmonar centroacinar. No observo derrame pleural ni neumotórax. Corazón de tamaño normal, sin derrame pericárdico. Grandes vasos mediastínicos de trayecto y calibre normal. Ateromatosis calcificada aortocoronaria. Linfonodo paratraqueal inferior derecho de 12 mm con calcificaciones. Sin lesiones óseas de carácter agresivo. Foco esclerótico en el sexto arco costal anterior derecho, posiblemente foco de enostosis. Imágenes hipodensas renales bilaterales de hasta 66 mm posiblemente quistes.

Impresión:
Los hallazgos descritos son sugerentes de una silicosis simple. Mínimo enfisema pulmonar.